HALLAZGOS: Examen técnicamente adecuado, con buena opacificación de la arteria pulmonar y sus ramas. No se observan defectos de llene en el árbol arterial pulmonar compatibles con trombos. Tronco de la arteria pulmonar de 26 mm de diámetro. Cardiomegalia con dilatación de la aurícula izquierda. Relación VD/VI < 1. Ateromatosis coronaria. Grandes vasos mediastínicos de calibre normales. Origen común del tronco arterial braquiocefálico y de la arteria carótida común derecha, como variante de la normalidad. Placas parietales calcificadas del arco aórtico, origen de la arteria subclavia izquierda y de la aorta descendente. No se observan linfonodos mediastínicos aumentados de tamaño. Leve derrame pleural bilateral con componente cisural. No se observa derrame pericárdico. Árbol traqueo-bronquial principal permeable. Engrosamiento septal liso bilateral de aspecto congestivo. Opacidades en vidrio esmerilado de los segmentos posteriores posteriores de ambos lóbulos inferiores. Esqueleto torácico sin lesiones traumáticas, de aspecto agresivo.
IMPRESIÓN: Examen sin evidencias de tromboembolismo pulmonar. Signos de congestión pulmonar. Leve derrame pleural bilateral. Opacidad en vidrio esmerilado bibasales, posiblemente de naturaleza congestiva. Parece menos probable inflamatorio-infeccioso Cardiomegalia con dilatación de la aurícula izquierda. Ateromatosis aortocoronaria y del origen de la arteria subclavia izquierda.